Informe de TC de tórax

Hallazgos:
Árbol tráqueo-bronquial principal permeable. Bronquiectasias cilíndricas en LID. No se observan imágenes de condensación, derrame pleural o neumotórax. No se demostró nódulos pulmonares mayores de 4 mm. No hay derrame pleural. Grandes vasos mediastínicos de calibre y trayecto normal. La aorta ascendente mide 31 mm y el tronco de la arteria pulmonar mide 22 mm. Algunas pequeñas placas de ateroma en el origen de la arteria subclavia izquierda. No se observan linfonodos mediastínicos aumentados de tamaño. Corazón aumentado de tamaño, leve crecimiento de aurícula izquierda. Pericardio fino. A nivel del cuerpo vertebral de T10 se observa una lesión de aspecto lítico con gruesas trabéculas en su espesor, sugerente de un hemangioma.

Impresión:
Discreta dilatación de aurícula izquierda. Bronquiectasias basales.